ANTECEDENTES:
Cáncer pancreático, estudio de etapificación.

DESCRIPCIÓN DE HALLAZGOS:
Vía aérea principal permeable. No se observa focos de condensación. Numerosos nódulos pulmonares bilaterales de límites mal definidos, sólidos, de distribución aleatoria, de distintos tamaños, la mayoría peribroncovasculares, el de mayor tamaño de 23 mm mm en el segmento anterior del lóbulo superior izquierdo. Además destaca la presencia de un tejido de partes blandas que envuelve el hilio pulmonar izquierdo y el segmento proximal de la aorta descendente, que mide aproximadamente 62 x 30 mm en su mayores dimensiones en el plano axial y que determina amputación de la rama apicoposterior de la arteria pulmonar izquierda. Además se observa un tejido similar de menor tamaño en relación al hilio pulmonar derecho, que también amputa la rama arterial apical del lóbulo superior. No se observa derrame pleural. Grandes vasos mediastínicos de calibre conservado. Troncos supraaórticos elongados. Placas de ateroma parcialmente calcificadas aórticas. Corazón de tamaño normal. Linfonodos paracardíacos izquierdos de hasta 13 mm y linfonodos en cadena mamaria interna izquierda de hasta 8 mm. Esqueleto torácico sin lesiones destructivas.

IMPRESIÓN:
Nódulos pulmonares bilaterales, masa hiliar y mediastínica izquierda y adenopatías mediastínicas izquierdas, compatibles con implantes secundarios. Ateromatosis aórtica.